Hallazgos: Vía aérea principal permeable. No se observa imágenes de condensación. Atelectasias subsegmentarias en lóbulos inferiores, mayor a izquierda. Nódulo pulmonar de 3 mm. en segmento basal posterior del lóbulo inferior derecho. No se observa derrame pleural ni neumotórax. Grandes vasos mediastínicos de trayecto y calibre normales, con algunas placas de ateroma parcialmente calcificadas parietales aórticas. Corazón de tamaño normal. Calcificaciones en arterias coronarias. Linfonodos mediastínicos e hiliares de tamaño normal. Nódulo hipodenso tiroideo izquierdo de 10 mm. Pequeña hernia hiatal por deslizamiento.
Impresión: Pequeño nódulo pulmonar derecho de naturaleza indeterminada. Ateromatosis cálcica aórtica de arterias coronarias. Nódulo tiroideo izquierdo.